Hallazgos:
Tráquea y bronquios principales permeables. Enfermedad pulmonar difusa fibrosante caracterizada por retículo, bronquiectasias por tracción, engrosamiento de los septos y distorsión de la arquitectura pulmonar, hallazgos predominantemente distribuidos hacia las bases, tanto en áreas peribroncovasculares como subpleurales. No se observa panal. Las imágenes en espiración muestran atrapamiento aéreo predominantemente hacia el lóbulo inferior izquierdo No se identifican focos de condensación pulmonar. Tampoco nódulos pulmonares mayores de 5 mm. Superficie pleural sin alteraciones evidentes. No se observa derrame ni calcificación pericárdica. Tronco de la arteria pulmonar levemente dilatado, mide hasta 30 mm. Resto de los grandes vasos mediastinicos de trayecto y calibre normales. Ateromatosis aortica. Linfonodo subaórtico aumentado de tamaño, mide hasta 11 mm, inespecífico dado contexto clínico. Espondilosis dorsal, con aumento de la cifosis dorsal. Discreta dilatación esofágica. Las imágenes de abdomen superior muestran colelitiasis.

Impresión:
Enfermedad pulmonar difusa fibrosante con patrón indeterminado para UIP. Signos de hipertensión pulmonar. Colelitiasis.